TC DE TÓRAX

DESCRIPCIÓN DE HALLAZGOS:
El nódulo del lobulo superior derecho no presenta cambios de su morfología ni tamaño, no mide más de 3 mm. No se observan focos de condensación ni signos de enfermedad intersticial. Grandes vasos de configuración y calibre normal. Corazón de tamaño conservado. No se observan linfonodos hiliares o mediastínicos aumentados de tamaño. Esteatosis hepática difusa.

IMPRESIÓN DIAGNÓSTICA:
Pequeño nódulo en el lóbulo superior derecho, que cumple criterios de benignidad (estable en tamaño en mas de dos años).